TC de tórax

Descripción de hallazgos:
Vía aérea principal permeable, de paredes engrosadas. No se observa focos de condensación ni nódulos pulmonares de carácter sospechoso. Tenue patrón de atenuación en mosaico pulmonar bilateral, con disminución de calibre de vasos de las áreas hipodensas. No se observa derrame pleural. Grandes vasos mediastínicos permeables y de calibre normal, con calcificaciones parietales de la aorta y los troncos supraaórticos. Corazón de tamaño normal, aumento de grosor de la pared del VI. Calcificaciones extensas de arterias coronarias y en el anillo mitral. No se observa derrame pericárdico. Linfonodos mediastínicos de tamaño normal. Marcapasos pectoral izquierdo con electrodos con extremos en orejuela derecha y tercio medio del VD. No se observa lesiones óseas de carácter agresivo. Calcificaciones perirrenales derechas ni distensión avanzada sinovial a derecha.

Impresión:
Ateromatosis aortocoronaria. Algunos signos de enfermedad de la vía aérea pequeña.